Informe de TC de tórax

Descripción de hallazgos:
Se cuenta con examen previo realizado el 2 de octubre para comparar respecto del cual persiste condensación del lóbulo superior derecho, con múltiples imágenes hipodensas con paredes captantes sugerentes de abscesos pulmonares, el mayor de los cuales alcanza 36 mm. de diámetro mayor, sin variaciones significativas respecto a estudio previo disponible. Leve derrame pleural bibasal, no organizado, de menor cuantía respecto a examen previo. Atelectasias bibasales. No han aparecido nuevos focos de condensación. Resto del examen sin hallazgos relevantes que consignar.

Impresión:
Control de neumonía del lóbulo superior derecho, complicada con abscesos pulmonares, sin cambios significativos respecto a estudio previo disponible. Derrame pleural bibasal, de menor cuantía respecto a examen previo. Atelectasias bibasales.